Tomografía computada de tórax
Descripción de hallazgos: Aorta torácica permeable y de calibre normal, sin imágenes parietales hiperdensas ni flap de disección. Orígenes de los troncos supraaórticos, del tronco celíaco, arteria mesentérica superior y arterias renales permeables. Tronco arterial pulmonar de calibre normal, sin trombos en sus ramas principales. Corazón de tamaño normal, sin derrame pericárdico. Linfonodos mediastínicos de tamaño normal. Vía aérea principal permeable. No se observa focos de condensación ni nódulos pulmonares sospechosos. Esqueleto torácico sin lesiones destructivas.
Impresión diagnóstica: Angiotc de tórax sin hallazgos significativos.